TC de tórax
Hallazgos: Tráquea y bronquiofuentes permeables. Grandes vasos mediastínicos de calibre y trayecto conservado. Pulmones bien insuflados. No se observan condensaciones. Los nódulos descritos en estudio previo no han presentado variación. No se observa nuevos nódulos. Superficies pleurales de características normales. Corazón de tamaño conservado. No se observa linfonodos mediastínicos aumentados de tamaño. En ventana ósea no se observan lesiones.
Impresión: Nódulos pulmonares bilaterales de aspecto indeterminado. No han presentado variación con respecto a estudio previo.